Descripción de hallazgos: La arteria pulmonar y sus ramas se opacifican adecuadamente tras la administración de medio de contraste. Múltiples defectos de llenado que ocupan casi totalmente el lumen de ramas segmentarias para segmento anterior de lóbulo superior e interlobar a derecha y segmento anterior del lóbulo superior, lobar de la língula e interlobar a izquierda. El tronco de la arteria pulmonar mide 23 mm de diámetro. La relación ventrículo derecho-izquierdo es mayor a 1. Corazón de tamaño normal. No se identifica derrame pericárdico. Aorta y grandes vasos permeables. Opacidades de relleno alveolar de base pleural en ambos lóbulos inferiores. No se observa derrame pleural.
Impresión: TEP bilateral de grado intermedio asociado a signos de sobrecarga del ventrículo derecho. Áreas de infarto en ambas bases pulmonares.